TC DE TÓRAX
HALLAZGOS: Persistencia de pequeños nódulos pulmonares, los dos mayores de 3 y 4 mm. en el segmento basal lateral del lóbulo inferior izquierdo (Imagen 118 y 120). Pleura y pericardio sin alteraciones. Corazón de tamaño normal. Grandes vasos mediastínicos de trayecto y calibre normal, catéter con reservorio con extremo distal en vena cava superior. No se identifican linfonodos aumentados de tamaño. Esqueleto torácico sin lesiones óseas traumáticas ni destructivas.
IMPRESIÓN: Control de nódulos pulmonares, sin cambios.